Descripción de hallazgos:
Examen técnicamente adecuado, con buena opacificación de la arteria pulmonar y sus ramas. No se observan defectos de llene en el árbol arterial pulmonar compatibles con trombos. Tronco de la arteria pulmonar de 26 mm de diámetro, en rango normal. Cámaras cardiacas de tamaño conservado, con relación VD/VI < 1. Calcificaciones en arterias coronarias. Resto de grandes vasos mediastínicos de calibre normal. Ateromatosis cálcica en aorta y vasos supraaórticos. No se observan linfonodos mediastínicos aumentados de tamaño. Hernia en la línea media supra umbilical, a nivel subesternal, con anillo de 30 x 42 mm, con contenido de tejido adiposo y líquido abdominal, sin signos de complicación. Placas pleurales en los tercios superiores torácicos sin cambios. Pericardio sin alteraciones. Árbol traqueo-bronquial principal permeable. Pulmones adecuadamente insuflados, sin imágenes de condensación ni nódulos. Cambios postquirúrgicos en la región esternal. El resto del esqueleto torácico no tiene lesiones. Espondilosis dorsal multisegmetnaria. Líquido abdominal perihepático y periesplénico. Esplenomegalia.

Impresión:
Examen sin evidencias de tromboembolismo pulmonar. Hernia en la línea media supra umbilical, a nivel subesternal, con líquido en su interior que impresiona en continuidad con ascitis de hemiabdomen superior. Ateromatosis de la aorta y vasos supraaórticos. Calcificaciones coronarias. Espondilosis dorsal.